HALLAZGOS:
Examen técnicamente adecuado, con buena opacificación de la arteria pulmonar y sus ramas. No se observan defectos de llene en el árbol arterial pulmonar compatibles con trombos. Tronco de la arteria pulmonar de 33 mm de diámetro. Relación VD/VI < 1. Grandes vasos mediastínicos sin alteraciones. No se observan linfonodos mediastínicos aumentados de tamaño. Corazón aumentado de tamaño. Leve derrame pericárdico. Leve derrame pleural bilateral. Árbol traqueo-bronquial principal permeable. Pulmones adecuadamente insuflados, sin imágenes de condensación. Se observa patrón de atenuación en mosaico en ambos pulmones. Minimo engrosamiento del intersticio periferico de predominio en bases. Atelectasias subsegmentarias en lóbulo medio y lóbulos inferiores. Acuñamiento anterior del cuerpo vertebral T12

IMPRESIÓN:
Examen sin evidencias de tromboembolismo pulmonar. Signos de hipertensión pulmonar. Cardiomegalia. Los hallazgos a nivel pulmonar impresionan en contexto de cierto grado de edema intersticial. Leve derrame pleural bilateral. Leve derrame pericárdico.